Informe de TC de tórax

Hallazgos:
Árbol traqueo-bronquial principal permeable. Traqueostomía bien posicionada, con extremo distal a 35 mm de la carina. Pulmones hipoinsuflados, con atelectasia pasiva de ambos lóbulos inferiores, y atelectasias subsegmentarias basales izquierdas. No se observan condensaciones ni nódulos mayores a 4mm, visibles en estudio previo. Derrame pleural bilateral, de mayor cuantia que estudio previo. Moderado a derecha, con contenido homogéneo, pero que impresiona loculado hacia superior. Leve derrame pleural izquierdo. Derrame pericárdico laminar. Leve cardiomegalia a expensas de cavidades izquierdas. Persiste aumento de calibre del tronco de la arteria pulmonar. Vasos supra-aórticos permeables, de calibre normal y sin estenosis en los segmentos explorados. No se observan linfonodos mediastínicos aumentados de tamaño. Esqueleto torácico sin lesiones. Sonda enteral avanzada hasta yeyuno.

Impresión:
Derrame pleural derecho probablemente loculado, Laminar derrame pericárdico. Resto del estudio sin cambios significativos.